Descripción de hallazgos: Árbol traqueo-bronquial principal permeable. Engrosamiento difuso de las paredes bronquiales. Bronquiectasias cilíndricas en lóbulo superior derecho, lóbulo medio y língula, con impactaciones mucosas de la vía aérea distal y algunos nodulillos centrolobulillares en dichos segmentos. Pequeño foco de relleno alveolar periférico en la língula. Opacidad nodular alargada de 18 mm en el segmento basal posterior del lóbulo inferior derecho, completamente calcificada, que impresiona en el lumen de una estructura bronquial, benigna, con aspecto de broncocele. Moderado a severo enfisema centrolobulillar y paraseptal, de predominio en lóbulos superiores, con múltiples bulas. La bula de mayor tamaño es de aproximadamente 7 cm y se encuentra en el segmento apical del lóbulo superior derecho. Nódulo de 3 del segmento basal lateral del lóbulo inferior derecho (imagen 196). No se observa nódulos pulmonares sospechosos. Cambios cicatriciales pleuropulmonares apicales, inespecíficos. No se identifica derrame pleural. Corazón de tamaño aumentado, por crecimiento del VD y la aurícula izquierda. Pericardio sin alteraciones. Grandes vasos mediastínicos de trayecto y calibre normales. Placas de ateroma hipodensas en la aorta descendente. Linfonodos mediastínicos de tamaño normal. Algunos linfonodos paratraqueales derechos e hiliares calcificados. Esqueleto torácico sin lesiones traumáticas ni infiltrativas evidentes. Quistes renales bilaterales. Imágenes densas esplénicas.
Impresión: Moderado a severo enfisema pulmonar buloso. Pequeño foco de relleno alveolar lingular, bronquiectasias bilaterales y signos inflamatorios bronquiales. Ateromatosis aórtica. Cardiomegalia.